Informe de TC de tórax

Hallazgos:
Corazón de tamaño normal. Mínimo derrame pericárdico en el aspecto anterior. Grandes vasos mediastínicos de trayecto calibre normal. Como variante anatómica se observa origen común de la carótida izquierda y el tronco braquiocefálico. Algunas calcificaciones parietales del arco aórtico y aorta descendente. Hernia hiatal con ascenso del fondo gástrico hacia el mediastino. No se identifica masa en mediastino anterior. Nódulo tiroideo derecho de 10 mm. Árbol traqueo-bronquial principal permeable. Banda densa parcialmente calcificada en el segmento superior del LID, de aspecto cicatricial. Se asocia a oclusión de un bronquio subsegmentario. Algunos focos de vidrio esmerilado y reticulo predominantemente en segmento lateral del LM y bases pulmonares. No se identifican nódulos pulmonares mayores a 3 mm. Superficie pleural sin alteraciones. Pequeña hernia diafragmática posterior derecha con contenido adiposo, sin signos de complicación. No identifico lesiones óseas destructivas. Cambios degenerativos de la columna y fractura con acuñamiento anterior de L1.

Impresión diagnóstica:
No se visualiza masa mediastínica anterior en este estudio. Hernia hiatal. Lesion de aspecto cicatricial en el segmento superior del LID. Leve derrame pericárdico. Focos de vidrio esmerilado inespecíficos. Enfermedad ateromatosa de la aorta.